Descripción de hallazgos: Árbol traqueo-bronquial principal permeable, bronquiectasias aisladas. No se observan imágenes de condensación. Nódulo de 6 mm (imagen 97) calcificado en segmento basal lateral lóbulo inferior izquierdo, junto con nódulos de hasta 4 mm en ambos pulmones. Patrón reticular en ambos lóbulos pulmonares superiores y segmento superior de lóbulos inferiores secundario a hipoventilación Leve enfisema paraseptal en la región superior Lesiones quísticas subpleurales, en ápices pulmonares. Bandas atelectásicas subsegmentarias en língula y segmentos basales del lóbulo inferior izquierdo. En región apical izquierda se observa engrosamiento pleural de 5 mm de atenuación grasa, resto de superficies pleurales y pericardio sin alteraciones. Corazón de tamaño normal. Aorta de trayecto y calibre normales, con ateromatosis en arco aórtico. Arteria pulmonar, vena cava superior e inferior con trayecto y calibre sin alteraciones. No se observan linfonodos mediastínicos aumentados de tamaño. Linfonodos axilares de hasta 8 mm. Leve bocio tiroideo Esqueleto torácico con cambios degenerativos. Sin evidencia de lesiones traumáticas ni líticas Cálculos renales bilaterales no obstructivos
Impresión: Enfisema pulmonar. Pequeños nódulos pulmonares, de hasta 4 mm, con mayor probabilidad un hallazgo benigno. Ateromatosis aórtica